Tomografía computada de tórax
Descripción de hallazgos: Vía aérea central permeable. No se observa focos de condensación. Persiste nódulo de 4 mm en la periferia del segmento lateral del lóbulo medio, sin cambios. No se observa derrame pleural. Grandes vasos mediastínicos de calibre normal. Corazón de tamaño normal. Linfonodos mediastínicos de tamaño normal. Reservorio en pared torácica anterior izquierda con catéter con extremo en vena yugular interna izquierda.
Impresión diagnóstica: Pequeño nódulo pulmonar del lóbulo medio estable en tamaño.